TC DE TÓRAX

ANTECEDENTES:
Lesión traqueal, neumotórax bilateral y neumomediastino, Covid 19, obesidad, se compara con Angiotc del 7 de mayo de 2020.

HALLAZGOS:
Vía aérea principal permeable. La rotura traqueal posterolateral derecha conocida de menor tamaño, mide 3,5 x 14 mm (a 25 mm de la carina), alcanza a estar cubierta por el extremo distal del tubo traqueal, que se ubica a 18 mm de la carina. Moderado neumotórax bilateral. Ha disminuido significativamente el enfisema extrapleural bilateral, de partes blandas en la pared toracoabdominal y el neumomediastino. Retroneumoperitoneo. Atelectasia completa de língula y lóbulo medio. El parénquima expandido presenta imágenes en vidrio esmerilado y algunos focos de condensación, principalmente periféricos. No se observa derrame pleural. Catéter central izquierdo con extremo distal en vena cava superior. Dos drenajes pleurales a derecha, uno de ellos con extremo rodeado de parénquima en el segmento anterior del lóbulo superior derecho y el otro con extremo en el espacio pleural medial y apical; el drenaje pleural izquierdo con extremo distal en la región anteroapical del espacio pleural. No se identificaron lesiones óseas de carácter agresivo ni traumático. Sonda enteral avanzada a abdomen. Grandes vasos mediastínicos de calibre normal. Corazón de tamaño normal. No se observa derrame pericárdico. Tampoco adenopatías. Diástasis de músculos de la pared abdominal anterior y superior. Ocupación de casi la totalidad de los senos maxilares y de la porción visible de las celdillas etmoidales.